TC de tórax
Hallazgos: Árbol tráqueo bronquial principal permeable. Grandes vasos mediastínicos de calibre y trayecto normal. Disminución de volumen de ambos campos pulmonares, asociado a opacidades reticulares finas intralobulillares. Y bronquioloectasias por tracción de predominio en lóbulos inferiores y periférico que han progresado levemente al comparar con examen previo de Enero. No se observa panalización. Atelectasias cicatriciales bi apicales. En ambos lóbulos inferiores se observan imágenes parcheadas de vidrio esmerilado y algunas pequeñas opacidades de relleno alveolar peribroncovascular de carácter inespecífico que se han sumado a las imágenes de fibrosis. Linfonodos mediastínicos levemente aumentados de tamaño sin cambios. No se observa derrame pleural ni neumotórax. Corazón de tamaño normal. No se observa derrame pericárdico. Dilatación del esófago torácico. Pequeñas imágenes nodulares corticales hiperdensas en riñón izquierdo y nefrolitiasis bilateral no obstructivo.
Impresión: Enfermedad pulmonar intersticial con elementos de fibrosis con signos de leve progresión al comparar con estudio previo. Las imágenes descritas de vidrio esmerilado y pequeñas opacidades de relleno alveolar agregadas impresionan corresponder acambios inflamatorios y podrían corresponder a compromiso infeccioso intercurrente.